Hallazgos: Estudio realizado en tomógrafo computado de 128 canales, con gatillado electrocardiográfico en aorta torácica, y adquisición en fase angiográfica. Se obtienen imágenes de calidad diagnóstica. Aorta torácica La válvula presenta morfología tricúspide, con extensa calcificación y engrosamiento de sus velos. Las calcificaciones afectan velos, comisuras y sitios de inserción, sin extensión subvalvular significativa. El score de calcio de la válvula aórtica es de 3482 UA. Calcificación del anillo mitral en su aspecto posterior con compromiso velo adyacente. Medidas (mm): Diámetros de anillo : 27.5 x 23 (área 4,82 cm2) Perímetro de anillo : 78 mm Senos de Valsalva : 34 x 33 x 32 Unión sino-tubular : 39 x 29 Aorta ascendente : 34 x 33 Arco aórtico : 29 Distancia tronco izquierdo - anillo : 19 mm. Distancia c. derecha - anillo : 22 mm. Ángulo mejor proyección de trabajo - Oblicua anterior izquierda : 12º - Caudal : 1º Corazón aumentado de tamaño con dilatación biauricular. Ateromatosis aórtica. No se observa derrame pericárdico. Arterias coronarias de origen convencional, dominancia derecha, con ateromatosis con predominio placas calcificadas, de mayor magnitud en la descendente anterior proximal. Otros hallazgos: Pulmones hipoinsuflados. Vía aérea principal permeable. Nódulo sólido cisural derecho de 6 mm (imagen 38), compatible con linfonodo intrapulmonar. No se observan focos de condensación. Adenopatía hiliar izquierda de 10 mm. No se observan lesiones óseas de aspecto agresivo. Extensos cambios degenerativos de la columna dorsolumbar. Ginecomastia bilateral, mayor a derecha.
Impresión: Signos de valvulopatía aórtica con esclerosis cálcica avanzada. Calcificación del anillo mitral. Cardiomegalia con dilatación biauricular. Enfermedad ateromatosa coronaria. Ateromatosis aórtica leve. Adenopatía hiliar izquierda.